Tomografía computada de tórax

Descripción de hallazgos:
Árbol traqueo bronquial principal permeable, con leve engrosamiento difuso de las paredes bronquiales. Se mantiene sin cambios la opacidad nodular de 11 mm en el segmento anterior del LSI (imagen 104). No hay variaciones significativas en la extensión del retículo periférico subpleural bilateral y peribroncovascular con gradiente ápico-basal, ni de las bronquiectasias y bronquiolectasias por tracción. Las opacidades en vidrio esmerilado bibasales mantienen similar magnitud y distribución. No ha aparecido panalización ni condensaciones. Engrosamiento pleuroparenquimatoso posterior, predominantemente hacia las bases y a izquierda, de mayor magnitud, asociado a derrame laminar izquierdo Corazón aumentado de tamaño a expensas de la aurícula derecha. Leve engrosamiento del pericardio, sin identificar derrame. Calcificaciones en el anillo valvular mitral, sin variaciones. Grandes vasos mediastínicos de trayecto normal. Placas de ateroma calcificadas en aorta, coronarias y tronco supraaórticos, con estenosis de al menos un 50% en el origen de las arterias subclavias, mayor a izquierda. Persisten de similar tamaño y características los linfonodos mediastínicos. Adenopatías hiliares pulmonares bilaterales de hasta 11 mm, de similar tamaño. Esqueleto torácico sin lesiones traumáticas ni infiltrativas evidentes. Leve dilatación difusa del esófago torácico, con pequeña hernia hiatal por deslizamiento. Se ha instalado un dispositivo marcapasos, con electrodos en aurícula y ventrículo derechos.

Impresión:
Control de enfermedad pulmonar intersticial difusa fibrótica con patrón no UIP, estable con respecto a estudio previo. Derrame pleural laminar izquierdo. Ateromatosis aorto-coronaria con estenosis significativa del origen de las arterias subclavias, mayor a izquierda. Cardiomegalia. Leve dilatación difusa del esófago torácico y pequeña hernia hiatal. Opacidad nodular focal del lóbulo superior izquierdo, estable.